Hallazgos: Examen técnicamente adecuado, con buena opacificación de la arteria pulmonar y sus ramas. No se observan defectos de llene en el árbol arterial pulmonar compatibles con trombos. Tronco de la arteria pulmonar de 28 mm de diámetro. Corazón aumentado de tamaño. Cámaras cardiacas de tamaño conservado, con relación VD/VI < 1. Grandes vasos mediastínicos sin alteraciones. Ateromatosis cálcica del arco aórtico y origen de la subclavia derecha. No se observan linfonodos mediastínicos aumentados de tamaño. Derrame pleural bilateral, moderado-severo a derecha y leve a izquierda. Leve derrame pericárdico. Árbol traqueo-bronquial principal permeable. Pequeñas áreas en vidrio esmerilado a nivel de lóbulo inferior derecho sugerente de focos parenquimatosos de origen inflamatorio infeccioso. Atelectasias subsegmentarias bibasales y en lóbulo medio. Nódulo pulmonar basal lateral derecho de 2 coma sólido plantea por un 70 mm, de naturaleza indeterminada. Esqueleto torácico sin lesiones traumáticas ni infiltrativas evidentes.
Impresión diagnóstica: Examen sin evidencias de tromboembolismo pulmonar. Derrame pleural bilateral, moderado - 0 derecha.. Leve derrame pericárdico. Cardiomegalia Nódulo sólido en el lóbulo inferior derecho de naturaleza indeterminada. Ateromatosis del arco aórtico calcificado.